Tomografía computada de tórax
Hallazgos: Árbol tráqueobronquial principal permeable. Han aparecido opacidades extensas pulmonares en vidrio esmerilado y focos de relleno alveolar en el LSD y en el LM, éstos últimos con una distribución peribroncovascular. Se acompaña de leve engrosamiento intersticial. Las opacidades nodulares peribroncovasculares en lóbulos superiores, presentan discreto mayor tamaño. Leve enfisema Cambios post pleurodesis izquierdas, sin cambios significativos. Derrame pleural de leve mayor cuantía y calcificaciones izquierdas sin variaciones significativas. Atelectasias pasivas adyacentes sin cambios. Leve engrosamiento septal basal que no era evidente en estudio anterior. Linfonodos mediastínicos e hiliares derechos de mayor tamaño y número respecto a examen previo, especialmente en la región para traqueal derecha, donde miden hasta 12 mm en el eje corto. Grandes vasos mediastínicos sin alteraciones sin cambios. Corazón de mayor tamaño. Aumento del derrame pericárdico. Catéter venoso central con extremo distal en vena cava superior. Resto del estudio sin otro cambios significativos respecto a examen anterior.
Impresión diagnóstica: Persisten los signos de un compromiso inflamatorio - Infeccioso pulmonar con extensión en el lóbulo superior derecho y lóbulo medio. Sus características no son específicas de infección por hongos. Adenopatías mediastínicas e hiliares de mayor número y tamaño. Aumento leve del derrame pericárdico y del derrame pleural. Resto de estudio sin otros cambios significativos respecto a examen anterior.